Descripción de hallazgos: Árbol traqueobronquial principal permeable. Bronquiectasias cilíndricas en lóbulo medio y, en menor grado, en los segmentos apical y posterior de lóbulo superior derecho, algunas con ocupación del lumen por secreciones y pequeños broncolitos distales. No observo focos de condensación. Nódulo de 10 mm en el segmento lateral del lóbulo medio, de bordes lobulados, con densidad de partes blandas, aparentemente dentro del lumen de un bronquio subsegmentario. (imagen 98). Otra imagen de similares características de 11 mm en el segmento posterior de lóbulo superior derecho (imagen 75). Pequeños nódulos pulmonares bilaterales menores de 5 mm (imágenes 59, 94, 136 y 97). Nódulo subpleural en el segmento apical del lóbulo superior derecho de 6 mm (imagen 61). Tenues opacidades en vidrio esmerilado en el lóbulo superior derecho periféricas. No observo engrosamientos ni derrame pleural. Corazón aumentado severamente de tamaño, a expensas de las aurículas. Válvula mitral protésica. No observo derrame pericárdico. Vasos mediastínicos y supraaórticos de calibre y trayecto conservados. Ateromatosis calcificada aortica. Adenopatía retrocrural derecha de 11mm. No observo otros linfonodos aumentados de tamaño. Esqueleto axial sin lesiones óseas traumáticas o destructivas. Suturas de esternotomía indemnes. Cálculos calcificados en el lumen vesicular.
Impresión: Nódulos pulmonares en lóbulo medio y lóbulo superior derecho que, por sus características, son sugerentes de broncoceles. Bronquiectasias en lóbulo medio y lóbulo superior derecho. Pequeños nódulos pulmonares bilaterales de naturaleza indeterminada. Tenue vidrio esmerilado en el lóbulo superior derecho, que pudiera ser de origen inflamatorio. Adenopatía retrocrural derecha, inespecífica. Colelitiasis. Cardiomegalia. Ateromatosis aórtica.